INFORME DE TC DE TÓRAX

HALLAZGOS:
Tráquea y bronquios principales permeables. Tubo traqueal situado a 2.5 cm. de la carina. Atelectasia parcial de los lóbulos inferiores. Moderado derrame pleural bilateral, mayor a izquierda. Leve neumotórax izquierdo. Grandes vasos mediastínicos de calibre y trayecto conservados, con algunas placas ateromatosas calcificadas parietales aórticas y en arteria subclavia izquierda. Pequeña burbuja de gas adyacente a vena subclavia izquierda. Corazón de tamaño conservado. Pericardio sin alteraciones. Calcificaciones en arterias coronarias y en plano valvular aórtico. No se observa linfonodos mediastínicos aumentados de tamaño. Tras la administración de medio de contraste por vía oral, hay salida de éste en esófago distal hacia el mediastino medio, donde se observa moderada cantidad de gas en un área mal delimitada, el que se extiende hacia el retroperitoneo. Sonda enteral con extremo en esófago distal. Catéter venoso yugular derecho con extremo distal en vena cava superior.

IMPRESIÓN:
Signos de perforación de esófago distal con moderado neumomediastino y retroneumoperitoneo. Leve neumotórax izquierdo. Derrame pleural bilateral asociado a atelectasia parcial de los lóbulos inferiores. Ateromatosis aórtica, de troncos supraaórticos y arterias coronarias.